Hallazgos: Vía aérea central permeable. Focos de condensación de predominio periféricos y posterior en lóbulos inferiores asociados a algunas bandas parenquimatosas y disminución de volumen. También se aprecian focos de vidrio esmerilado parcheados en lóbulos superiores y medio de localización periférica y algunos peribroncovasculares. Visualmente la estimación del compromiso del parénquima pulmonar impresiona corresponder a menos del 20%. No observo derrame pleural ni neumotórax. Corazón de tamaño normal. Leve derrame pericárdico. Grandes vasos mediastínicos de trayecto y calibre normales. Linfonodos mediastínicos menores de 10 mm. Esqueleto torácico sin lesiones de aspecto agresivo. Caja torácica de configuración tipo pectum excavatum (índice de Haller 5,2). el borde posterior del esternón y apófisis xifoides improntan las cámaras cardíacas derechas.
Impresión: Neumonía multifocal con patrón altamente sugerente de COVID-19. Leve derrame pericárdico. Pectum excavatum.